Descripción de hallazgos:
El árbol tráqueo bronquial principal se observa permeable. Tubo endotraqueal en posición adecuada. Línea venosa en vena cava superior. Foco de condensación en ambos lóbulos inferiores. No se observa neumotórax ni derrame pleural. Acúmulo de secreciones a nivel de la carina. Bandas atelectásicas en el lóbulo medio. Silueta cardíaca discretamente aumentada de tamaño. No se observa derrame pericárdico.